TC de tórax
Descripción de hallazgos: Árbol traqueo-bronquial principal permeable. No se observa focos de condensación. Nódulo de vidrio esmerilado que mide 9 mm ubicado en el segmento superior del LII. Pequeños nódulos pulmonares bilaterales de hasta 4 mm. Opacidad focal poligonal de 12 mm en segmento medial del lóbulo medio, posiblemente inflamatoria. Mínimo enfisema pulmonar, mayor en lóbulos superiores. Corazón de tamaño normal. Calcificaciones en válvula aórtica. Grandes vasos mediastínicos de trayecto y calibre normal. Ateromatosis calcificada de aorta y coronarias. Superficies pleurales y pericárdica sin alteraciones. No se observan linfonodos mediastínicos aumentados de tamaño. No se observa masas ni imágenes quísticas en el mediastino. Esqueleto torácico sin lesiones destructivas.
Impresión: Nódulos pulmonares bilaterales de naturaleza indeterminada, uno de ellos subsólido. Se sugiere controlar en tres meses. Ateromatosis calcificada aortocoronaria. Mínimo enfisema pulmonar.